INFORME DE TC DE TÓRAX
DESCRIPCIÓN DE HALLAZGOS: Persiste leve dilatación ectásica de la Aorta ascendente. Control de aneurisma disecante de la aorta descendente con extensión caudal a abdomen, presenta prótesis endovascular bien situada, con anclaje proximal posterior a emergencia de arteria subclavia izquierda y extremo distal a altura de cuerpo vertebral T8, persiste inmediatamente caudal al extremo distal de la prótesis amplia comunicación del lumen verdadero con el falso, asociado a abundante paso de contraste al lumen falso y escaso trombo mural, sin cambios significativos al comparar con examen previo. Arteria pulmonar de calibre normal, permeable. Tráquea y bronquios fuentes de trayecto y calibre normal, permeables. No hay signos de derrame pleural ni neumotórax. Pequeño nódulo de naturaleza indeterminada en segmento anterior del lóbulo medio, sin cambios respecto del estudio previo. No se identifican adenopatías mediastínicas, hiliares ni axilares.
IMPRESIÓN DIAGNÓSTICA: Control de aneurisma disecante de aorta torácica descendente, con prótesis endovascular in situ, sin cambios al comparar examen previo. Nódulo pulmonar en lóbulo medio, sin cambios respecto de estudio previo.